Tomografía computada de tórax

Hallazgos:
Árbol traqueo-bronquial principal permeable. Engrosamiento de las paredes bronquiales del lóbulo medio y de ambos lóbulos inferiores, con algunos tapones mucosos. Enfisema centroacinar y paraseptal, mayor a derecha. Opacidades en vidrio esmerilado en el lóbulo inferior derecho y lóbulo medio, con algunos focos de condensación en el segmento lateral del lóbulo medio. Escasas bronquiolectasias por tracción inferiores derechas. Atelectasias subsegmentarias bibasales. No se identifican nódulos pulmonares mayores de 5 mm. Superficies pleurales y pericardio sin alteraciones. Corazón de tamaño normal. Grandes vasos mediastínicos de trayecto y calibre normales. Placas de ateroma calcificadas en aorta torácica, arterias coronarias y vasos supraaórticos. Adenopatías paratraqueales bilaterales de hasta 11 mm y adenopatías sub carinal de 13 mm. Secuelas de fracturas costales a derecha.

Impresión:
Opacidades en vidrio esmerilado y algunos focos de condensación en lóbulo medio e inferior derecho, aspecto inflamatorio infeccioso. Engrosamiento de las paredes bronquiales bilaterales, de posible origen inflamatorio infeccioso. Enfisema pulmonar. Adenopatías mediastínicas. Ateromatosis de aorta torácica, arterias coronarias y vasos supraaórticos.